INFORME DE TC DE TÓRAX

HALLAZGOS:
Árbol traqueo-bronquial principal permeable. Nódulo sólido de 3 mm en el lóbulo inferior derecho, sin cambios. No se observan focos de condensación. Bandas densas de aspecto cicatricial, sin cambios. Persiste en tenue engrosamiento pleural basal posterior izquierdo, sin cambios Resto de superficies pleurales y pericardio sin alteraciones. Corazón de tamaño normal. Grandes vasos mediastínicos de trayecto y calibre normales. Placa de ateroma calcificada en el arco aórtico. No se observan linfonodos mediastínicos aumentados de tamaño. Secuelas de fractura de la 7 a la 10 costillas derechas. Calcificación tiroidea izquierda.

IMPRESIÓN DIAGNÓSTICA:
Pequeño nódulo pulmonar derecho, estable en tamaño.